TC de tórax

Descripción de hallazgos:
Examen técnicamente adecuado, con buena opacificación de la arteria pulmonar y sus ramas. No se observan defectos de llene en el árbol arterial pulmonar compatibles con trombos. Tronco de la arteria pulmonar de 24 mm de diámetro. Cámaras cardiacas de tamaño conservado, con relación VD/VI < 1. Grandes vasos mediastínicos sin alteraciones. No se observan linfonodos mediastínicos aumentados de tamaño. PICCLINE derecho con extremo distal en vena cava superior. Superficies pleurales y pericardio sin alteraciones. Árbol traqueo-bronquial principal permeable. Extenso compromiso pulmonar bilateral tanto periférico como peribroncovascular, caracterizado por vidrio esmerilado y condensación, el vidrio esmerilado predomina en las regiones anteriores y superiores y las condensaciones hacia posterior y en las bases. No se identifican nódulos sospechosos. Esqueleto torácico sin lesiones de aspecto agresivo. En las porciones visibles del abdomen se identifica un nódulo suprarrenal derecho de 24 mm y -3 UH y colecistolitiasis.

Impresión:
Examen sin evidencias de tromboembolismo pulmonar. Extenso neumonía multifocal con patrón sugerente de COVID 19. Nódulo suprarrenal derecho, indeterminado. Colecistolitiasis.